TC de tórax
Antecedentes clínicos: Síndrome febril.
Hallazgos: Vía aérea permeable Focos de aumento atenuación esmerilado multifocales bilaterales, algunos redondeados, que afectan principalmente los lóbulos inferiores. Pequeña condensación basal lateral izquierda. Algunas opacidades lineales atelectásicas subpleurales. No se observa derrame pleural. Aorta y arteria pulmonar de calibre conservado. Corazón de tamaño normal. Linfonodos hiliares y mediastínicos de tamaño normal. Esófago de grosor conservado. Estructura ósea sin lesiones.
Impresión: Opacidades en vidrio esmerilado multifocales sospechosas de neumonía covid.